TC de tórax

Hallazgos:
Examen limitado por artefacto de movimiento. Se logra adecuada opacificación de la arteria pulmonar la que es de calibre normal a nivel de su tronco principal. En la arteria para los segmentos basal lateral y posterior del lobulo inferior derecho se observa un defecto de llene lineal compatible con trombo filiforme. Los vasos mediastínicos principales de habitual configuración. No se observa linfonodos aumentados de tamaño a este nivel. Parénquima pulmonar regularmente insuflado. No se observan focos de condensación pulmonar. Fenómenos hipoventilatorios bibasales hacia los segmentos posteriores. No hay evidencias de derrame pleural ni neumotórax. Corazón levemente aumentado de tamaño, sin derrame pericárdico. Aorta de calibre normal, con múltiples calcificaciones parietales. Incidentalmente, se observa la presencia de una hernia hiatal con ascenso del fondo gástrico a través del hiato esofágico. La vía aérea principal de calibre normal y permeable.

Impresión:
Tromboembolia pulmonar segmentaria . Hernia hiatal.